TOMOGRAFÍA COMPUTADA DE TÓRAX

DESCRIPCIÓN DE HALLAZGOS:
Aorta torácica permeable y de calibre normal, sin imágenes espontáneamente hiperdensas ni flap de disección. Origen de los troncos supraaórticos, tronco celíaco, arteria mesentérica superior y de arterias renales permeables. Tronco de la arteria pulmonar de calibre normal. No se observa defecto de llene sugerentes de trombos en ramas arteriales pulmones principales. Corazón de tamaño normal. Linfonodos mediastínicos de tamaño normal. Vía aérea principal permeable. No se observa imágenes de condensación. No se observa derrame pleural ni neumotórax. Pectus excavatum.

IMPRESIÓN:
AngioTC de tórax sin hallazgos patológicos.